Tomografía computada de tórax

Hallazgos:
Cambios post quirúrgicos por lobectomía izquierda. Vía aérea principal permeable. No se observa imágenes de condensación. Nódulos pulmonares bilaterales de hasta 3 mm sin cambios. Nódulos subpleurales bilaterales, que no han variado significativamente de tamaño respecto a estudio previo. Derrame pleural izquierdo laminar, que persiste sin variaciones respecto a exámenes previos. No se observa derrame pleural a derecha. Grandes vasos mediastínicos de trayecto y calibre conservados. No se observa linfonodos mediastínicos ni hiliares aumentados de tamaño. Corazón de tamaño conservado. Leve cantidad de líquido pericárdico.

Impresión diagnóstica:
Nódulos pulmonares bilaterales de naturaleza indeterminada, sin variaciones significativas respecto a estudio previo. Derrame pleural laminar izquierdo residual.